TC de tórax

Descripción de hallazgos:
Árbol traqueo-bronquial principal permeable. Bronquiectasias cilíndricas en el segmento medial del LID y escasas en el LII. Dos nódulos de 2 mm en el segmento lateral y anteromedial del LII, con mayor probabilidad benignos (IM 96 y 99), ambos sin cambios desde Julio del 2013. Superficies pleurales y pericardio sin alteraciones. Corazón de tamaño normal. Grandes vasos mediastínicos de trayecto y calibre normales. El tronco de la arteria pulmonar mide 28 mm. . No se observan linfonodos mediastínicos aumentados de tamaño. Pequeña imagen hipodensa con foco esclerótico en 6 costilla derecha de aspecto no agresivo. Lesión hipodensa en lóbulo tiroideo derecho de 20mm. Dos imágenes densas en pared torácica anterior, una de 3 mm y una de 2 mm

Impresión:
Pequeños nódulos pulmonares de aspecto inespecífico, estables. Bronquiectasias basales, mayores a derechas. Nódulo tiroideo derecho.